INFORME DE TC DE TÓRAX

HALLAZGOS:
Examen técnicamente adecuado, con buena opacificación de la arteria pulmonar y sus ramas. No se observan defectos de llene en el árbol arterial pulmonar compatibles con trombos. Tronco de la arteria pulmonar de 23 mm de diámetro. Cámaras cardiacas de tamaño conservado, con relación VD/VI < 1. Grandes vasos mediastínicos sin alteraciones. No se observan linfonodos mediastínicos aumentados de tamaño. Superficies pleurales y pericardio sin alteraciones. Árbol traqueo-bronquial principal permeable. Compromiso parenquimatoso bilateral difuso, caracterizado por focos de vidrio esmerilado de predominio periférico y basal, asociado focos de condensación hacia las bases. No se identifican nódulos sospechosos. Esqueleto torácico sin lesiones aspecto agresivo. En los segmentos visibles del abdomen se identifica disminución difusa de la densidad hepática.

IMPRESIÓN:
Examen sin evidencias de tromboembolismo pulmonar. Hallazgos altamente sugerentes de neumonía COVID 19. Esteatosis hepática.